TOMOGRAFÍA COMPUTADA DE TÓRAX

HALLAZGOS:
Adecuada representación de arteria pulmonar y sus ramas. No se identifican defectos de llene en ramas principales y segmentarias. Árbol tráqueo-bronquial principal permeable. Grandes vasos mediastínicos de trayecto y calibre normal. Tronco de arteria pulmonar de calibre normal, mide 20mm. Moderado derrame pleural derecha, asociado a foco de condensación. Atelectasia basal izquierda. No se observa linfonodos mediastínicos aumentados de tamaño. Corazón de tamaño normal. Pericardio normal, sin engrosamiento ni derrame.

IMPRESIÓN:
Examen sin evidencias de tromboembolismo pulmonar. Moderado derrame pleural derecho, asociado a foco de condensación, no es posible precisar si corresponde a foco neumónico o atelectasia pasiva.